INFORME DE TC DE TÓRAX
HALLAZGOS: Árbol traqueo bronquial principal permeable. Tenues opacidades reticulares periféricas bilaterales de predominio basal, asociada a mínima cantidad de bronquiolectasias por tracción. No se observan fenómenos de panalización no se observan imágenes de condensación ni nódulos mayores a 3 mm. Engrosamientos pleurales en forma bilateral en parches, algunas de ubicación basal y subpulmonar, la mayoría de ellas con calcificaciones gruesas en su interior. No se observa derrame pleural. Corazón de tamaño normal. No se observa derrame pericárdico. Grandes vasos mediastínicos son de trayecto y calibre normales. Calcificaciones en la aorta ascendente en la pared posterior escasas y hacia anterior en la raiz,. Calcificaciones en el cayado y aorta descendente así como también de algunas de sus ramas coronarias. Linfonodos mediastínicos menores de 10 mm. Esqueleto torácico sin lesiones destructivas.
IMPRESIÓN: Placas pleurales bilaterales, compatibles con enfermedad pleural relacionada al asbesto. Enfermedad pulmonar intersticial fibrosa, con mayor probabilidad una asbestosis. Ateromatosis calcificada aorto-coronaria.